Tomografía computada de tórax
Hallazgos: Árbol traqueo-bronquial principal permeable. No se observa imágenes de condensación. Cambios postquirúrgicos en el segmento apicoposterior del lóbulo superior izquierdo. Persiste opacidad nodular en vidrio esmerilado de 7 mm en el segmento basal anteromedial del lóbulo inferior izquierdo (imagen 194) e imagen nodular de 5 mm en el segmento lateral del lóbulo inferior izquierdo (imagen 125), ambas sin cambios significativosdesde 2017. Cisura accesoria del lóbulo superior izquierdo, como variante anatómica por No han aparecido otros nódulos. Superficies pleurales y pericardio sin alteraciones. Corazón de tamaño normal. Grandes vasos mediastínicos de trayecto y calibre normales. No se observa linfonodos mediastínicos mayores de 10 mm. Linfonodo paratraqueal izquierdo bajo de menor tamaño, actualmente mide 4 mm (medía 7 mm). Esqueleto torácico sin lesiones traumáticas ni infiltrativas evidentes. IMRESION: Cambios postquirúrgicos del lóbulo superior izquierdo. Nódulos pulmonares del lóbulo inferior izquierdo sin cambios significativos.